Tomografía computada de tórax

Antecedentes clínicos del aneurisma de la aorta ascendente en control. Coartación aórtica reparada. Se dispone de tomografía computada del año 2017 y 2018 para comparar. Hallazgos. Válvula aórtica bicúspide bicomisural con rafe fusionado derecha - izquierda tipo Sievers 1, con mínima esclerosis cálcica en el aspecto anterior velo no coronariano (52 unidades Agatston). Dilatación de aorta ascendente proximal con diámetro de hasta 55 mm en la recontrucción multiplanar (previo 53 mm) en la región proximal, afinándose hacia distal. Las medidas aórticas a las siguientes: Anillo valvular 19 mm. Signos de Valsalva 34 mm. Unión sino tubular 35 mm. Aorta tubular ascendente 55 mm Ascendente distal: 29 mm Cayado aórtico 20 mm. Istmo 14,7 mm. Aorta descendente proximal 18mm. Aorta descendente supradiafragmática 15 mm. No se han agregado áreas de disección ni hematomas murales aórticos. Tronco vasculares supraaórticos sin variación. Corazón de tamaño normal. Arteria pulmonar de calibre conservado. No se han agregado adenopatías en mediastino. Tráquea y bronquios de calibre normal. Discreta área de fibrosis focal en segmento basal anteromedial. Atelectasias subsegmentaria lingular. No se identifican lesiones nodulares pulmonares ni áreas de condensación. No se observa derrame pleural. Paredes del tórax sin variación.

Impresión:
Válvula aórtica bicúspide con mínima esclerosis valvular. Aneurisma de aorta torácica ascendente con leve aumento de su diámetro al comparar con estudios previos. Resto del examen sin variaciones significativas.